TC de tórax

Descripción de hallazgos:
Vía aérea principal permeable. No se observa focos de condensación ni han aparecido nódulos sospechosos. Mínimo enfisema paraseptal y centrolobulillar, sin cambios. No se identifics derrame pleural ni engrosamientos pleurales. Corazón de tamaño normal. No se observs derrame ni engrosamiento pericárdico. Vasos mediastínicos de calibre y trayecto normales. Ateromatosis aórtica, de predominio calcificado. No se observa linfonodos mediastínicos ni hiliares aumentados de tamaño. Esqueleto torácico sin lesiones óseas traumáticas ni destructivas.

Impresión diagnóstica:
Examen sin evidencias de diseminación intratorácica. Leve enfisema pulmonar, sin cambios respecto a examen previo. Ateromatosis aórtica.